Tomografía computada de tórax
Antecedentes clínicos: Neumonía.
Hallazgos: Tráquea y bronquios permeables. Signos de edema pulmonar intersticial caracterizado por un engrosamiento paredes bronquiales, cisuras y de septos interlobulillares. Foco aumento atenuación en vidrio esmerilado y condensación en el lóbulo superior izquierdo, centrolobulillar y peribronquial conrelativo respeto de la periferia pulmonar. Adherencia pleural diafragmática derecha. Aorta torácica de trayecto y calibre conservado. Placas de ateroma en la pared aórtica y arterias coronarias. Cambios post cirugía de revascularización miocárdica. By-pass aortocoronarios permeables. Aumento calibre de la arteria pulmonar, mide 34 mm. Corazón aumentado de tamaño. Linfonodos mediastínicos levemente aumentados de tamaño, de hasta 12 mm. Suturas metálicas esternales. No se observan lesiones óseas destructivas o infiltrativas.
Impresión: Cardiomegalia. Signos de edema pulmonar. Focos de relleno alveolar y vidrio esmerilado superior izquierdo que puede corresponder a un compromiso infeccioso o un edema alveolar asimétrico.